Informe de TC de tórax

Antecedentes:
Nódulo pulmonar.

Hallazgos:
Tráquea y bronquios permeables. Se observan pequeños nódulos bilaterales no mayores de 3 mm. Banda atelectásica basal izquierda y opacidades hipoventilatorias. No se observan focos de condensación. Superficies pleurales normales. Aorta torácica y arteria pulmonar de calibre conservado. Corazón de tamaño normal. Linfonodos hiliares y mediastínicos sin alteraciones. Estructura ósea sin lesiones.

Impresión:
Examen sin hallazgos significativos.